Descripción de hallazgos: La arteria pulmonar y sus ramas presentan adecuada opacificación tras la administración de medio de contraste. No se observa defectos de llenado intraluminales. El tronco de la arteria pulmonar mide 28 mm de diámetro. La relación ventrículo derecho-izquierdo es menor a 1. No se identifica derrame pericárdico. Disminución de volumen global con componente atelectásico de todo el lóbulo inferior derecho y gran parte del lóbulo inferior izquierdo Opacidades de relleno alveolar bilaterales con mayor representación en lóbulo superior izquierdo. Derrame pleural bilateral de carácter leve. No se observan linfonodos mediastínicos aumentados de tamaño. Catéter venoso central ingresando por vena yugular interna derecha con su extremo distal a nivel de vena cava superior.
Impresión: Examen negativo para TEP. Disminución de volumen global con atelectasia de ambos lóbulos inferiores. Opacidades de relleno alveolar en lóbulo superior izquierdo. Derrame pleural bilateral de carácter leve.